Descripción de hallazgos: Examen técnicamente adecuado, con buena opacificación de la arteria pulmonar y sus ramas. No se observan defectos de llene en el árbol arterial pulmonar compatibles con trombos. Tronco de la arteria pulmonar de 27 mm de diámetro. Cámaras cardiacas de tamaño conservado, con relación VD/VI < 1. Grandes vasos mediastínicos sin alteraciones. No se observan linfonodos mediastínicos aumentados de tamaño. Se aprecia tejido de partes blandas en el mediastino anterior, que puede corresponder a remanente de tejido timico. Superficies pleurales y pericardio sin alteraciones. Árbol traqueo-bronquial principal permeable. Pulmones adecuadamente insuflados, sin imágenes de condensación ni nódulos. Pequeñas bandas atelectasicas subsegmentarias basales derechas. Esqueleto torácico sin lesiones. Incidentalmente se aprecia aumento del tamaño del bazo, mide 16,2 cm.
Impresión diagnóstica: Examen sin evidencias de tromboembolismo pulmonar. Tejido de partes blandas en el mediastino anterior, que puede corresponder a remanente timico. Esplenomegalia.